TC DE TÓRAX
HALLAZGOS: Árbol traqueobronquial principal permeable. No se observa focos de condensación. Nódulo sólido de 6 mm en segmento posterior del LSD (imagen 101), nódulo 4 mm en segmento apicoposterior izquierdo (imagen 110) y otro de 4 mm en el segmento anterior de lóbulo superior izquierdo (imagen 128), sin variaciones significativas. Nódulo en vidrio esmerilado apicoposterior de lóbulo superior izquierdo de 5 mm (imagen 49), sin cambios. Los otros pequeños nódulos de hasta 3 mm también se mantienen sin cambios. No han aparecido nuevos nódulos. Quiste aéreo de 7 mm basal lateral derecho sin cambios. Persiste banda atelectásica basal posterior izquierda. Corazón de tamaño normal. Placas calcificadas en origen de coronaria izquierda. Grandes vasos mediastínicos de trayecto y calibre normal. Placas calcificadas aórticas y supraaórticas. Superficies pleurales y pericardio sin alteraciones. No se observa adenopatías mediastínicas ni axilares. Esqueleto torácico sin lesiones de aspecto agresivo.
IMPRESIÓN DIAGNÓSTICA: Nódulos pulmonares bilaterales estables. Resto sin cambios significativos que consignar.